Hallazgos:
Tronco de la arteria pulmonar adecuadamente contrastado y permeable, mide aprox. 24 mm. No se observan defectos de llene en sus ramas principales ni segmentarias. No se observan trombos intracardiacos. Catéter de arteria pulmonar ingresado por vía yugular derecha, con extremo distal en rama del segmento anterior del lóbulo superior derecho. Derrame pericárdico leve. Árbol tráqueo-bronquial principal permeable. Tubo endotraqueal a 15 mm de la carina. Grandes vasos mediastínicos de trayecto y calibre normal. Moderado derrame pleural derecho asociado a condensación atelectásica del lóbulo inferior. Condensación atelectásica del lóbulo inferior izquierdo. Neumotórax moderado a izquierda y marginal a derecha. No se observa linfonodos mediastínicos aumentados de tamaño. Suturas de estereotomía continuas. Se observan tres tubos de drenaje mediastínicos anteriores subcifoideos. Ateromatosis cálcica de la aorta. Vía venosa yugular izquierda con extremo distal en tronco venoso braquiocefálico izquierdo. Sonda enteral con extremo distal en estómago. Electrodos de marcapaso.

Impresión:
Examen negativo para TEP: Derrame pleural derecho asociado a condensación atelectásica del lóbulo inferior. Condensación atelectásica del lóbulo inferior izquierdo. Moderado neumotórax izquierdo y marginal derecho. Tubo endotraqueal en situación baja. Catéter de arteria pulmonar en rama intrapulmonar.